TC de tórax

Hallazgos:
Adecuado contraste de la arteria pulmonar y sus ramas, no se observa defectos de llenado sugerentes de trombos. Tronco de la arteria pulmonar de calibre normal. Corazón de tamaño normal, no se observa derrame pericárdico. Aorta torácica permeable y de calibre normal. Leve ascenso de la cúpula frénica izquierda. No se observa derrame pleural. Tampoco se observaron adenopatías. Vía aérea principal permeable. Discreto engrosamiento parietal bronquial. Atelectasias en banda bibasales. No se observa focos de condensación ni nódulos de carácter sospechoso. Nódulo calcificado de 6 mm en el segmento superior del lóbulo inferior derecho, benigno. Pequeño quiste aéreo en la língula de 8 mm, inespecífico. Trayecto de catéter de derivación continuo subcutáneo por hemitórax derecho. Catéter central periférico derecho con extremo distal en vena cava superior. Sin lesiones óseas de carácter agresivo.

Impresión:
Sin evidencias de tromboembolismo pulmonar.